TC de tórax
Descripción de hallazgos: Tráquea y bronquios principales permeables. Engrosamiento difuso, de aspecto inflamatorio, de paredes bronquiales. Leve dilatación cilíndrica de bronquios subsegmentarios en lóbulo medio y língula. No se demostró nódulos o masas pulmonares. Bandas atelectásicas en la língula, y en menor medida lóbulo medio. Corazón de tamaño normal, grandes vasos mediastino de calibre conservado. Moderada calcificación de la aorta torácica. Ganglios calcificados en región subcarinal e hilio pulmonar derecho. Disminución de la densidad de la sangre, con mayor visualización de las paredes miocárdica es en este estudio no contrastado, compatible con anemia.
Impresión: Cambios de aspecto inflamatorio de la vía aérea, inespecífico. Ateroma de la aorta torácica. Finas atelectasias multisegmentarias.